Hallazgos: Conglomerado de adenopatías en mediastino medio comprimiendo la traquea proximal por su pared posterior y lateral izquierda, reduciendo su diámetro transverso a aproximadamente 8 mm en ese segmento. Las adenopatías de mayor tamaño alcanzan aproximadamente 3,8 cm de diámetro. Adenopatías paraesofágicas de hasta 18 mm de diámetro. Adenopatías cervicales inferiores de hasta 3,5 cm. Linfonodo paracardiaco derecho de 8 mm de diámetro. La vena cava superior se observa permeable, discretamente desplazada por la masa de adenopatías. Aorta y arteria pulmonar de trayecto y calibre normal. Placas ateromatosas calcificadas en las paredes del arco aortico. Pulmones bien insuflados, sin sombras de condensación ni nódulos. No se observa derrame pleural. Corazón de tamaño normal.
Impresión diagnóstica: Adenopatías mediastinicas y cervicales, compatible con desorden linfoproliferativo.